Tomografía computada de tórax
Hallazgos: Foco de condensación en el segmento anterior del lóbulo superior derecho, basal posterior y lateral del lóbulo inferior izquierdo, segmento medial del lóbulo medio, basal anterior y basal medial del lobulo inferior derecho. No se observa derrame pleural ni neumotórax. Aorta torácica, tronco de arteria pulmonar y troncos arteriales supraaórticos de calibres normales y permeables. Corazón de tamaño normal sin derrame pericárdico. No se observan adenopatías mediastínicas.
Impresión diagnóstica: Imagen compatible con neumonia multifocal.